Informe de TC de tórax
Hallazgos: Adecuado contraste de la arteria pulmonar y sus ramas principales. No se observa defectos de llene sugerentes de trombos. Tronco arterial pulmonar de calibre normal. Corazón de tamaño normal, con adecuada relación entre sus cámaras. No se observa derrame pericárdico. Aorta torácica de calibre normal. No se identifica adenopatías mediastínicas. Vía aérea principal permeable. No se observa focos de condensación ni nódulos pulmonares sospechosos. Esqueleto torácico sin lesiones destructivas ni traumáticas. Aumento de la densidad del tejido adiposo subcutáneo de la región epigástrica, inespecífico.
Impresión: Sin evidencia de tromboembolismo pulmonar.